Tomografía computada de tórax
Hallazgos: Vía aérea principal permeable. Opacidades en vidrio esmerilado de distribución en parche en el segmento apical del lóbulo superior derecho. Finas opacidades reticulares pulmonares periféricas de predominio basal y mayores a derecha. Nódulo calcificado en lóbulo superior derecho, benigno. Dos pequeños nódulos cisurales de hasta 3 mm a derecha, de aspecto no agresivo. Nódulos de 2 mm en el segmento basal lateral del lóbulo inferior derecho (imagen 110) y en el segmento apicoposterior de lóbulo superior izquierdo (imagen 49). No se observa derrame pleural. Grandes vasos mediastínicos permeables y de calibre conservado. Corazón de tamaño normal. Linfonodos mediastínicos de tamaño normal. Reservorio de quimioterapia subcutáneo pectoral derecho con catéter con extremo distal insinuado en aurícula derecha. Leve dilatación de algunas arterias bronquiales en el mediastino hasta 2,5 mm. Pequeña calcificación mamaria derecha. Esqueleto torácico sin lesiones destructivas.
Impresión diagnóstica: Pequeños nódulos pulmonares bilaterales de naturaleza indeterminada. Opacidades en vidrio esmerilado en el lóbulo superior derecho, que pueden ser de origen inflamatorio. Algunos cambios fibróticos pulmonares bilaterales.